INFORME DE TC DE TÓRAX

DESCRIPCIÓN DE HALLAZGOS:
Árbol tráqueo bronquial principal permeable. No se observan focos de condensación ni nódulos sospechosos mayores a 4 mm. Atelectasia subsegmentaria lingular. Superficies pleurales y pericardio sin alteraciones. Corazón de tamaño normal. Aorta y arteria pulmonar de calibre y trayecto conservados. Dilatación de la vena ácigos hasta 16 mm. No se observa linfonodos hiliares ni mediastínicos mayores de 10 mm. Esqueleto torácico sin lesiones destructivas.

IMPRESIÓN:
Sin evidencias sugerentes de TBC o desorden linfoproliferativo. Dilatación de la vena ácigos, en el contexto de su patología de base . Pequeña atelectasia subsegmentaria lingular.